INFORME DE TC DE TÓRAX

ANTECEDENTES:
Obs síndrome de linfoproliferativo. Sepsis de foco no precisado.

HALLAZGOS:
Masa mediastínica y conglomerado de adenopatías mediastínicas, hiliares y supraclaviculares descritas en estudios previos, sin cambios. Persiste también el engrosamiento intersticial y numerosos nódulos bilaterales. Derrame pleural bilateral y simétrico. Persiste foco de condensación en lóbulo superior derecho, que ha aumentado de tamaño al comparar con estudio anterior que sugiere un foco infeccioso a este nivel Corazón y grandes vasos sin cambios. Catéter de drenaje pleural derecho en la base del tórax. No se observan signos tromboembolismo pulmonar.

IMPRESIÓN:
Aumento del foco de condensación del lóbulo superior derecho que puede corresponder a una neumonía. Resto del estudio sin variaciones.